Hallazgos:
Árbol traqueo-bronquial principal permeable. No se observa imágenes de condensación. Nódulos pulmonares de 2 mm en el segmento superior del LID (Imagen 119) y de 2 mm (Imagen 187) en el segmento medial de LM, sin cambios en relación a estudio previo. Los nódulos en vidrio esmerilado en el segmento medial del LM de 5 mm (Imagen 174) y de 2 mm en segmento apical del lóbulo superior derecho (imagen 51), no ha variado de tamaño. Se observa otro pequeño nódulo subpleural de 5mm (Imagen 220), ya presente previamente, sin cambios. No se observa aparición de nuevos nódulos. Superficies pleurales y pericardio sin alteraciones. Corazón de tamaño normal. Grandes vasos mediastínicos de calibre y trayecto normales. El pequeño vaso mediastínico subaórtico de 2 mm persiste sin cambios. No se observa linfonodos mediastínicos o hiliares aumentados de tamaño. Reservorio de quimioterapia en pared torácica izquierda, con extremo distal en vena cava superior. Esqueleto torácico sin evidencia de lesiones traumáticas ni infiltrativas evidentes.

Impresión diagnóstica:
Pequeños nódulos pulmonares, estables. Resto del examen sin cambios con respecto a estudio previo.